TOMOGRAFÍA COMPUTADA DE TÓRAX
HALLAZGOS: Artefacto de movimiento que degrada la calidad imagen. Vía aérea central permeable. Contenido hipodenso en bronquios segmentarios para el lóbulo inferior derecho. Foco de condensación que compromete el segmento anterior del lóbulo superior derecho y medial del lóbulo medio con colección hidroaérea en su interior que mide 69 x 47 x 20 mm en sus ejes anteroposterior, transverso y cefalocaudal respectivamente. Engrosamiento septal del parénquima pulmonar derecho adyacente al foco descrito. Otro foco de condensación de similares características se observan en el segmento apicoposterior del lóbulo superior izquierdo, con colección hidroaérea en su espesor de la 17 x 18 x 15 mm. Derrame pleural derecho moderado, mayor en la región inferior y que no respeta la posición declive, asociado a atelectasia pasiva de los segmentos basal posterior y lateral del lóbulo inferior derecho. Se asocia a mínimo neumotórax anterior. Aumento de densidad del tejido adiposo pericárdico derecho. No se observa derrame pericárdico. Corazón de tamaño normal. Adenopatías paratraqueales inferiores derechas de hasta 12 mm. Linfonodos prominentes en los restantes compartimentos mediastínicos. Calibre del tronco arteria pulmonar en límite alto, mide 31 mm. El resto de los grandes vasos mediastínicos de trayecto calibre normales. Placas de ateroma calcificadas en el arco aórtico. Las mamas son asimétricas, con mayor entidad tejido en el lado derecho. No se observa lesiones óseas traumáticas ni infiltrativas. Espondilosis dorsal.
IMPRESIÓN: Condensaciones excavadas compatibles con abscesos pulmonares en ambos lóbulos superiores. Derrame pleural derecho moderado con signos de tabicación. Mínimo neumotórax derecho. Ateromatosis aórtica.